Tomografía computada de tórax

Descripción de hallazgos:
Arbol traqueo-bronquial principal permeable. Divertículo traqueal. Opacidad nodular de 8 mm en segmento medial del lóbulo medio (imagen 162), sin cambios al comparar con estudio previo. No se identifican focos de condensación. Banda atelectásica basal derecha y lingular izquierda sin variación. No se observa derrame pleural ni pericárdico. Corazón de tamaño normal. Grandes vasos mediastínicos de calibre y trayecto normal. Pequeñas placas parietales calcificadas aórticas. No se observa linfonodos mediastínicos aumentados de tamaño. Signos de patología degenerativa en segmentos dorsales superiores. Lesión esclerórica en arco costal posterior de 3era costilla izquierda, de aspecto benigno. Reservorio de quimioterapia sobre pectoral mayor izquierdo con extremo distal en vena cava superior.

Impresión diagnóstica:
Pequeña opacidad nodular en el lóbulo medio, sin cambios. Bandas atelectásicas bilaterales sin cambios.